Tomografía computada de tórax

Hallazgos:
Se obtiene adecuada opacidad de arteria pulmonar y sus ramas. No se observan defectos de llene de árbol arterial pulmonar compatibles con trombos. En el tronco de la arteria pulmonar de calibre normal, mide 25 mm. Grandes vasos mediastínicos de calibre conservado. Placas ateromatosas hipodensas parcialmente calcificadas en aorta y troncos supraaórticos. Extensas calcificaciones en vasos coronarios. Corazón de tamaño normal, con relación VD / VI menor 1. Árbol traqueobronquial principal permeable. Engrosamiento bronquial difuso bilateral. Pequeño traqueocele en el aspecto posterolateral derecho. Pequeños nódulos centrolobulillares en lóbulo superior izquierdo, principalmente en língula y en el lóbulo medio. Se asocian algunas imágenes impactación mucosa y engrosamiento bronquial. Bandas atelectásicas de aspecto cicatricial en lóbulo superior derecho y lóbulo medio, asociados a bronquiectasias y calcificaciones parenquimatosas. Múltiples nódulos con patrón de calcificación benigno de hasta 12mm, en todos los lóbulos pulmonares. No se observa derrame pleural ni pericárdico. No se identifican linfonodos mediastínicos aumentados de tamaño. Secuelas de fracturas en arcos costales derechos inferiores. Lesión lítica en cuerpo vertebral de T10, indeterminada. Marcados cambios degenerativos de la columna dorsal.

Impresión:
Examen negativo para tromboembolismo pulmonar. Atelectasias cicatriciales en lóbulo superior derecho y lóbulo medio, y múltiples nódulos calcificados pulmonares, de aspecto secuelar. Nódulos centrolobulillares que pueden estar en contexto de compromiso inflamatorio - infeccioso, posiblemente crónico. Ateromatosis aortocoronaria y de vasos supraaórticos. Lesión lítica en cuerpo vertebral dorsal, indeterminado. Según antecedentes considerar estudiar en forma dirigida.